Informe de TC de tórax
Antecedentes clínicos: Neumonía. Derrame pleural.
Hallazgos: Catéter de drenaje pleural basal posterior derecho. Ha disminuido significativamente el derrame pleural, actualmente leve y en la región posterior. Ha disminuido también significativamente la atelectasia y condensación pulmonar. Bandas atelectásicas gruesas en el lóbulo inferior y lóbulo o medio, con disminución de volumen global en el lóbulo inferior. Gruesa banda atelectásica en el lóbulo inferior izquierdo. Corazón aumentado de tamaño. Aumento calibre la arteria pulmonar, mide 32 mm. Vía venosa en vena cava superior. No se observan adenopatías hiliares o mediastínicas. Estructura ósea sin lesiones destructivas o infiltrativas. Vesícula en porcelana y colelitiasis.
Impresión: Disminución significativa del derrame pleural derecho. Disminución de la condensación y atelectasia pulmonar derecha. Cardiomegalia y aumento de calibre de la arteria pulmonar.